INFORME DE TC DE TÓRAX

HALLAZGOS:
Árbol tráqueo-bronquial principal permeable. No se observan imágenes de condensación. Se ha resuelto la opacidad paracardíaca izquierda descrita en examen previo. Opacidades reticulares y áreas con atenuación en vidrio esmerilado de predominio basal y periférico, asociadas a bronquiectasias y bronquioloectasias por tracción. En segmento basal posterior de LID se observan algunas imágenes quísticas. No se observan áreas de panalización. Atelectasia del lóbulo medio, sin cambios, No se observa derrame pleural. Grandes vasos mediastínicos de trayecto y calibre normal. Linfonodos hiliares y mediastínicos sin cambios. Corazón de tamaño normal.

IMPRESIÓN DIAGNÓSTICA:
Sin hallazgos sugerentes de diseminación secundaria en el tórax. Enfermedad pulmonar intersticial fibrosa sin cambios significativos.